TC de tórax
Antecedentes: Insuficiencia renal crónica en peritoneo - diálisis, sospecha de hipertensión pulmonar.
Hallazgos: Adecuado contraste de la arteria pulmonar y sus ramas principales. No se identifica trombos de aspecto agudo ni crónico. Tronco de la arteria pulmonar de calibre normal, mide 20 mm. Aorta torácica de calibre normal, permeable, con placas de ateroma parcialmente calcificadas parietales, así como en los troncos supraaórticos. Stent en vena yugular interna derecha distal y vena cava superior, que se encuentra completamente trombosado. Las venas yugulares internas, subclavia y braquiocefálica izquierdas son muy pequeñas y se acompañan de desarrollo de extensas colaterales venosas en el mediastino superior y la pared toracoabdominal, las que llevan el drenaje venoso junto con el sistema ácigos a la vena cava inferior. Corazón de tamaño normal. No se observa derrame pericárdico. Extensas calcificaciones en arterias coronarias. No se observa adenopatías mediastínicas. Vía aérea principal permeable. Enfisema pulmonar centrolobulillar. No se observa focos de condensación. Atelectasias subsegmentarias en lóbulo medio y base pulmonar izquierda. No se identifica nódulos pulmonares sospechosos. Esqueleto torácico sin lesiones destructivas, presenta alteración difusa de densidad compatible con enfermedad renal crónica. Moderada cantidad de líquido libre peritoneal, posiblemente en contexto de peritoneo-diálisis.
Impresión diagnóstica: Sin evidencias de tromboembolismo pulmonar. Stent trombosado en vena cava superior y signos de TVP crónica cervical bilateral, según lo descrito. Ateromatosis aortocoronaria y de troncos supraaórticos. Enfisema pulmonar.